Hallazgos: Árbol tráqueo-bronquial principal permeable. Incontables nódulos pulmonares bilaterales sólidos con distribución aleatoria, que han aumentado en cantidad y tamaño. Estos nódulos presentan diferentes tamaños, algunos confluyen, destacando los ubicados en el segmento basal lateral del LII (imagen 216) de 19 mm peribroncovascular y otro con base en la cisura derecha (imagen 130) de 12 mm. Engrosamiento nodular del intersticio septal y peribroncovascular bilateral, que predomina a derecha. No se observa focos de condensación. Leve derrame pleural bilateral mayor a derecha. En este estudio no contrastado se observa algunos nódulos pleurales bilaterales sólidos, el mayor a derecha de 15 mm en el lóbulo inferior. Corazón de tamaño normal. No se observa derrame pericárdico. Adenopatías mediastínicas e hiliares bilaterales que han aumentado en relación al examen previo y que tienden a confluir conformando masas mal delimitadas, especialmente en el hilio derecho, que determina disminución de calibre de los bronquios principales de este lado. También se observa adenopatías cervicales inferiores y axilares, mayores a izquierda de hasta 20 mm. Los grandes vasos del mediastino impresionan de calibre conservado, sin embargo, los conglomerados adenopáticos improntan la vena cava superior y las ramas principales de la arteria pulmonar. Calcificaciones parietales aórticas. Osteólisis de la cuarta vértebra dorsal y fijación vertebral posterior con barras metálicas y tornillos. Nódulo hipodenso tiroideo izquierdo de 17 mm. Hígado aumentado de tamaño, heterogéneo, con múltiples lesiones focales, la mayor delimitable en este estudio contrastado de 25 mm, ubicada en el lóbulo derecho. Adenopatías retroperitoneales confluentes que engloban los vasos principales. Engrosamiento nodular de las porciones visibles del peritoneo y líquido laminar en la gotera parietocólica izquierda.
Impresión: Compromiso pulmonar bilateral intersticio - nodular, mayor que en examen previo, compatible con linfangitis carcinomatosa. Adenopatías cervicales inferiores, axilares, mediastínicas e hiliares bilaterales, mayores que en examen previo. Derrame pleural y engrosamiento pleural nodular bilateral de aspecto secundario. Compromiso secundario hepático, peritoneal y retroperitoneal.